Tomografía computada de tórax
Antecedentes clínicos: CA de recto operado. Nódulos pulmonares operado.
Descripción de hallazgos: Cambios quirúrgicos en los lóbulos inferiores. No se observan nódulos pulmonares sospechosos ni focos de condensación. No se observa derrame pleural. Corazón y grandes vasos sin cambios. Aterosclerosis aórtica y coronaria. Linfonodos mediastínicos e hiliares de tamaño normal. Estructura ósea sin lesiones.
Impresión: Examen sin signos de compromiso secundario actual en el tórax